Informe de TC de tórax

Hallazgos:
Vía aérea principal permeable. Pulmones bien insuflados, sin imágenes de condensación. Persiste nódulo de 3 mm en el segmento apical del lóbulo superior derecho y nódulo paracisural del lobulo medio sin cambios. No se observa derrame pleural ni neumotórax. Grandes vasos mediastínicos de trayecto y calibre conservados. La arteria vertebral izquierda nace del arco aórtico como una variante anatómica. Corazón de tamaño conservado. No se observan linfonodos mediastínicos mayores de 10 mm.

Impresión:
Nódulos pulmonares derechos sin cambios.